TC de tórax

Descripción de hallazgos:
Árbol tráqueo-bronquial principal permeable. Nódulo hipodenso en lobulo tiroideo izquierdo, mide aprox. 8mm Pulmones bien insuflados. Nódulos pulmonares sin variaciones con respecto a examen previo. (segmento anterior LSD, segmento lateral LM, segmento anterior LID, segmento basal lateral LID y LII) El mayor de ellos mide 6 mm y se ubica en el segmento lateral del lóbulo medio Opacidades reticulares asociado a bronquiectasias por tracción en segmentos basal posterior derecho sin variacion. No se observa derrame pleural. Grandes vasos mediastínicos de trayecto y calibre normal. Calcificaciones parietales del arco aortico. No se observa linfonodos mediastínicos aumentados de tamaño. Corazón de tamaño normal. No se observa derrame pericardico.

Impresión:
Control de nódulos pulmonares sin cambios significativos respecto a estudio previo.